Tomografía computada de tórax

Hallazgos:
Árbol traqueo-bronquial principal permeable. Pulmones adecuadamente insuflados, sin imágenes de condensación. Linfonodo subpleural en la cisura menor. En el segmento basal lateral del lóbulo inferior izquierdo se observa tres nódulos periféricos sólidos, el de mayor tamaño mide 8 mm. (Imagen 324). Fino retículo periférico pulmonar bilateral de predominio basal, asociado a leve engrosamiento septal y tenue vidrio esmerilado, no se observa panalización. Osificaciones dendritiformes en la periferia del segmento superior del lóbulo inferior derecho. Superficies pleurales y pericardio sin alteraciones. Corazón de tamaño normal. Calcificaciones aortocoronarias y en el anillo mitral. Grandes vasos mediastínicos de trayecto y calibre normales. No se observan linfonodos mediastínicos aumentados de tamaño. Esqueleto torácico sin lesiones. Espondilosis de la columna dorsolumbar. Esclerosis de cuerpos vertebrales lumbares, inespecífica.

Impresión:
Nódulos pulmonares en el LII, de naturaleza indeterminada. Enfermedad pulmonar intersticial leve con algunos elementos de fibrosis. Calcificaciones aortocoronarias.